Tomografía computada de tórax

Hallazgos:
Arbol tráqueo bronquial principal de calibre conservado y permeable. Pequeño foco lobulillar en vidrio esmerilado de 10 mm, en el limite entre el segmento lingular superior y el anterior del lobulo superior izquierdo. Pequeños nódulos centrolobulillares en ambos lobulos superiores, posiblemente por bronquiolitis respiratoria asociada a tabaco. Nódulo de 5 mm. en el segmento posterior del lóbulo superior derecho. No se identifica derrame pleural ni neumotórax. Aorta torácica, tronco de arteria pulmonar y troncos arteriales supraaórticos de calibre normal. Placas de ateromatosis cálcicas parietales aórticas. Linfonodos mediastínicos pre-traqueales y paratraqueales menores a 10 mm. Corazón de tamaño normal sin derrame pericárdico.

Impresión diagnóstica:
El foco lobulillar izquierdo puede corresponder a un proceso infeccioso. Se sugiere control en 1 mes con TC de torax en protocolo de baja dosis para certificar desaparición de éste. Nódulo pulmonar derecho de naturaleza indeterminada. Ateromatosis cálcica aórtica.